TC de tórax

Hallazgos:
Árbol traqueo-bronquial principal permeable, con bronquiectasias cilíndricas y varicosas bilaterales, sin cambios. Enfermedad pulmonar difusa, con vidrio esmerilado bilateral, algunas áreas de atrapamiento aéreo y numerosos quistes de predominio basal. Han aumentado el número de quistes y algunos de los ya presentes han aumentado de tamaño respecto a primer examen. Nódulos pulmonares bilaterales parcialmente calcificados estables en tamaño. No han aparecido otros nódulos pulmonares. Sutura en la periferia del lóbulo inferior derecho. No se observa derrame pleural ni pericárdico. Corazón y grandes vasos sin variaciones No se observan linfonodos mediastínicos aumentados de tamaño. Reservorio de quimioterapia en región supraclavicular izquierda con extremo distal en vena cava superior. Resto sin cambios significativos.

Impresión:
Control Ca gástrico, sin signos de diseminación intratorácica. Enfermedad pulmonar difusa y enfermedad quística pulmonar (amiloidosis y LIP) pulmonar, con aumento del componente quístico respecto a primer examen.